Hallazgos:
Intubación monobronquial derecha. Secreciones en bronquio fuente derecho con extensión a bronquio lobar superior que determinan estenosis de la vía aérea a este nivel. Focos de condensación - Atelectasia en ambos lóbulos inferiores. No identifico nódulos sospechosos. No se identifica derrame pleural, neumotórax ni neumomediastino. Corazón aumentado de tamaño a expensas de cavidades izquierdas. Sin derrame pericárdico. . Grandes vasos mediastínicos de trayecto y calibre normales. No se observan adenopatías mediastínicas. Esqueleto torácico sin lesiones de aspecto agresivo.

Impresión:
Intubación monobronquial. Secreciones en bronquio fuente y lobar superior derecho. condensación-atelectasia subsegmentaria bibasal en ambos lóbulos inferiores,. Cardiomegalia a expensas de cavidades izquierdas.